Tomografía computada de tórax

Hallazgos:
Tráquea y bronquios de calibre normal, permeables. Secreciones traqueales. Se ha instalado un tubo de drenaje pleural en el aspecto anterior del hemitórax derecho, con resolución del bolsillo anterior respecto a estudio previo. También se observa significativa disminución del bolsillo superior y del componente cisural. Persiste moderado derrame en el aspecto posterior y basal con presencia de algunas burbujas. Leve derrame pleural izquierdo, que impresionan de menor cuantía. Reexpansión del campo pulmonar derecho, persistiendo atelectasias de los segmentos basales del lóbulo inferior. Similar compromiso atelectásico del lóbulo inferior izquierdo. No se han agregado focos de condensación. Escaso neumotórax laminar a derecha. Se definido mejor una colección asociada al trayecto fistuloso retrotraqueal de 29 mm, con contenido líquido aéreo, adyacente a la cavidad pleural apical derecha. Persiste un trayecto fistuloso en el plano las partes blandas de la región cervical anterior izquierda, con solución de continuidad hacia la superficie cutánea. Material de sutura en relación al trayecto fistuloso. No se han agregado nuevas colecciones mediastínicas. Corazón de tamaño normal. Arteria pulmonar levemente dilatada, sin cambios. Ascenso gástrico anterior retro esternal, sin variación significativa, con sonda enteral que transcurre a través de su lumen. Pequeños linfonodos en mediastino, menores de 10mm. Catéteres yugular derecho sin cambios. Leve a moderado enfisema de las partes blandas de la pared torácica derecha y región cervical, de menor cuantía. Resto del estudio sin hallazgos relevantes que consignar..

Impresión:
Dos tubos de drenaje pleural derechos con significativa disminución del derrame, siendo actualmente de leve a moderada cuantía. Persiste leve derrame pleural izquierdo. Reexpansión parcial del campo pulmonar derecho. Trayecto fistuloso retrotraqueal en mediastino posterior, evidenciando en control actual contenido líquido aéreo en su interior. Resto del examen sin variaciones significativas.